Hallazgos: Examen con artefacto de movimiento y realizado en espiración, en estas condiciones: Árbol traqueo-bronquial principal permeable. Pulmones sin imágenes de condensación ni nódulos sospechosos. Pequeña banda atelectásica basal derecha. Algunos fenomenos hipoventilatorios relacionados al decubito. Superficies pleurales y pericardio sin alteraciones. Corazón de tamaño normal. Prótesis valvular aórtica. Grandes vasos mediastínicos de trayecto y calibre normales. Ateromatosis aórtica y coronaria. No se observan linfonodos mediastínicos aumentados de tamaño. Esqueleto torácico sin lesiones traumáticas ni infiltrativas. Alambres de esternotomía continuos. Electrodos epicárdicos
Impresión diagnóstica: Examen sin hallazgos significativos.